Hallazgos:
Adecuada opacificación de la arteria pulmonar y sus ramas principales, no identificando defectos de llene en el árbol arterial pulmonar sugerente de tromboembolismo. Catéter venoso central yugular derecho, con extremo distal en vena cava superior e imagen sospechosa de trombo adosado a su trayecto en vena cava superior. Corazón de tamaño normal, con relación VD / VI menor de 1. Pericardio fino, sin derrame. No se aprecia derrame pleural significativo. El tronco de la arteria pulmonar medida a nivel de su bifurcación presenta un diámetro de 35 mm. Árbol traqueo-bronquial principal permeable. Pulmones hipoinsuflados. Se retira el tubo traqueal. Aumento significativo de las opacidades pulmonares multifocales, agregándose en este control numerosas imágenes de condensación predominantemente peribronquiales, más abundantes en lóbulos superiores, língula y lóbulos inferiores. Persisten en menor cuantía algunas opacidades en vidrio esmerilado asociadas a engrosamiento de los septos. Aorta torácica de calibre normal. Calcificaciones en el arco aórtico, aorta ascendente y origen de subclavia izquierda. Linfonodos mediastínicos menores de 10mm. Resolución del enfisema subcutáneo de las partes blandas de la pared torácica anterosuperior. Esqueleto torácico sin cambios.

Impresión diagnóstica:
Estudio sin evidencias de tromboembolismo pulmonar. Control de neumonía COVID 19, con aumento significativo en extensión y densidad de las opacidades pulmonares. Imagen sospechosa de trombo adosado al catéter en vena cava superior, artefacto de flujo parece menos probable. Dilatación del tronco de la arteria pulmonar. Resto sin cambios.